HALLAZGOS: Árbol traqueobronquial principal permeable. Engrosamiento bronquial difuso. No han aparecido imágenes de condensación. La masa central del segmento apicoposterior del lóbulo superior izquierdo conocida que se controla ha aumentado de tamaño y con leve mayor extensión hacia segmentos superior del lóbulo inferior izquierdo, actualmente mide 72 x 81 x 104 mm se en sus diámetros transverso, anteroposterior y longitudinal respectivamente (previamente 62 x 80 x 93 mm), La lesión descrita muestra bordes irregulares, realce heterogéneo y algunas áreas centrales hipodensas de aspecto necrótico, se encuentra marginada parcialmente de vidrio esmerilado y asocia engrosamiento de los septos y de la pared del bronquio para el segmento apicoposterior del lóbulo superior izquierdo, con posterior amputación del mismo. La extensión al tejido adiposo del mediastino superior con retracción de la superficie pleural, sin variaciones significativas. La rama de la arteria pulmonar izquierda y la vena pulmonar superior izquierda presentan mayor disminución de calibre por compresión, sin amputación. Amplio contacto de la masa con el arco aórtico y de la aorta descendente, sin cambios. Los dos nódulos pulmonares sólidos de 5 y 10 mm ubicados en el segmento basal posterior del lóbulo inferior izquierdo permanecen estables (imagen 262 y 290 respectivamente). Moderado enfisema centroacinar y paraseptal, de predominio lóbulos superiores, con algunas bulas enfisematosas de hasta 49 mm a derecha, sin cambios. Engrosamiento pleuroparenquimatoso apical pulmonar derecho, sin variaciones. No se identifica derrame pleural ni derrame pericárdico. Corazón de tamaño normal. Discreta ateromatosis de los vasos supraaórticos y del cayado de la aorta. Las adenopatías paraaórticas, paratraqueales inferiores e hiliares izquierdas, de hasta 11 mm, persisten de similar tamaño. Esqueleto torácico sin lesiones óseas destructivas evidentes. El resto del estudio sin nuevos hallazgos que consignar.
IMPRESIÓN: Control de masa pulmonar de aspecto neoplásica del lóbulo superior izquierdo, de mayor tamaño y extensión que en estudio previo. Estabilidad de los nódulos pulmonares izquierdos, que pueden corresponder a metástasis. Adenopatías mediastínicas e hiliares izquierdas, estables. Moderado enfisema pulmonar, estables.